TC DE TÓRAX

HALLAZGOS:
Árbol tráqueo-bronquial principal permeable. Moderado enfisema de predominio paraseptal en ambos lóbulos superiores. No se observa imágenes de condensación. Opacidades reticulares periféricas en zonas posteriores en zonas medias de ambos pulmones, mayor a derecha. Nódulo sólido de 5 mm (imagen 50) en el segmento anterior del LCD. Otro de 4 mm. (imagen 88) en segmento basal posterior del LID. Nodulo de 4 mm (imagen 56) en segmento superior del LII. Se identifican dos nódulos de base pleural de 5 mm (imagen 108) y el otro de 4 mm (imagen 71) en el pulmón derecho y en el pulmón izquierdo, de 3 mm (imagen 78), inespecíficos. Superficies pleurales y pericárdicas sin alteraciones. Corazón de tamaño normal. Tronco de la arteria pulmonar mide 24 mm. Ateromatosis cálcica aorto-coronaria y en troncos supraaórticos. Lesión esclerótica en cuerpo de T1, probablemente foco de enostosis. Aumento de tamaño del lóbulo tiroideo izquierdo. Nódulo suprarrenal derecho de 15 mm de diámetro, redondeado, homogéneo, con una densidad de 4 UH Dos imágenes de aspecto quístico renal izquierdo

IMPRESIÓN:
Moderado enfisema pulmonar de predominio en lóbulos superiores. Signos enfermedad pulmonar intersticial, con mayor probabilidad relacionada tabaco (RB-ILD o DIP). Nódulos pulmonares de carácter indeterminado. Ateromatosis cálcica aorto-coronaria y de troncos supraaórticos. Adenoma suprarrenal derecho.